Informe de TC de tórax
Hallazgos: Árbol traqueo-bronquial principal permeable. Atelectasia lineal basal izquierda. Pulmones sin imágenes de condensación. Tenues opacidades parcheadas bilaterales en vidrio esmerilado, constituyendo un patrón en mosaico, asociadas a escaso retículo subpleural en segmentos basales y leve engrosamiento septal. Pequeños nódulos pulmonares bilaterales de hasta 5 mm, algunos calcificados, benignos Superficies pleurales y pericárdica sin alteraciones. Corazón de tamaño normal. Grandes vasos mediastínicos de trayecto y calibre normales. Calcificaciones parietales aórticas. No se observa linfonodos mediastínicos mayores de 10 mm de diámetro menor. Esqueleto torácico sin lesiones traumáticas ni destructivas evidentes. Aumento de volumen y densidad del tejido celular subcutáneo de la pared torácica anterior y superior a izquierda. Nefrolitiasis izquierda de 1 y 2 mm no obstructivas.
Impresión: Aumento de volumen y densidad del subcutáneo de la pared torácica anterosuperior izquierda, que puede corresponder a foco contuso. Leves signos de edema intersticial pulmonar.